Descripción de hallazgos:
Tráquea y bronquios fuentes permeables. Grandes vasos mediastínicos de calibre y trayecto conservado. Pulmones escasamente insuflados con artefacto de movimiento . Existe atelectasia parcial del lóbulo inferior derecho y bandas atelectásicas en segmento antero-medial del lóbulo inferior izquierdo. No se observan nódulos. No se observa derrame pleural ni neumotórax. Silueta cardíaca de tamaño conservado. No se observa linfonodos mediastínicos aumentados de tamaño. Sonda transesofagica con su extremo distal en estomago. En cortes abdominales altos destaca extenso neumoperitoneo y extensa lesión heterogénea hepática adyacente a la vesicula biliar e infiltrando el ángulo hepático de colon.

Impresión diagnóstica:
Examen pulmonar sin evidencias de implantes secundarios. Imagen compatible con Neo de vesicula con compromiso secundario del colon e higado. Neumoperitoneo.